TC de tórax

Hallazgos:
Árbol tráqueo-bronquial principal permeable. Aorta de calibre normal, con algunas placas de ateroma calcificadas. No se observan imágenes de disección, hematoma intramural ni ulcera penetrante. Arteria pulmonar de calibre normal, no se observan defectos de llene es este estudio. Leve dilatación de arterias bronquiales, hallazgo inespecifico. Pulmones bien insuflados, sin imágenes de condensación ni nódulos. Atelectasia plana en relación a la cisura mayor derecha. No se observa derrame pleural. No se observa linfonodos mediastínicos aumentados de tamaño. Corazón de tamaño normal. No se observan fracturas costales ni de cuerpos vertebrales.

Impresión:
Examen sin hallazgos sugerentes de síndrome aórtico agudo. No se observan alteraciones a nivel de arterias intercostales.